Tomografía computada de tórax
Hallazgos: El nódulo de 6 mm. del lóbulo inferior derecho no presenta variaciones. No se observan focos de condensación. Grandes vasos y corazón normales. Linfonodos mediastínicos sin alteraciones.
Impresión: Nódulo pulmonar derecho sin cambios al comparar con estudio anterior.